TC de tórax

Hallazgos:
Focos de condensación - atelectasia y opacidad en vidrio esmerilado en segmentos basales posterior y lateral del lóbulo inferior derecho. Bandas atelectásicas bilaterales y atelectasias subsegmentarias de ambos lóbulos inferiores. Pequeño nódulo pulmonar sólido de 4 mm en el segmento basal lateral del LID, inespecífico. No se observa neumotórax. Pericardio sin alteraciones. No se identifica derrame pleural. Leve engrosamiento pleuro-parenquimatoso apical bilateral, inespecífico. Corazón de tamaño aumentado. Calcificaciones en las arterias coronarias. Dilatación de la aorta ascendente, con un calibre de hasta 45 mm. Resto de los grandes vasos mediastínicos de trayecto y calibre normales. Ateromatosis cálcica de la aorta y de vasos supra-aórticos. No se observan linfonodos mediastínicos aumentados de tamaño. Fracturas de aspecto compresivo de los cuerpos vertebrales de T6, T9 y T11, esta última con leve retropulsión de fragmentos hacia el canal raquídeo. Fractura del arco costal anterior de T7. Fractura en tres partes y cabalgadas de los arcos costales de T8 y T9. Fractura en dos partes y desplazada del arco costal de T10. Fractura de los arcos costales posteriores de T11 y T12. Fractura antigua consolidada del arco costal posterior izquierdo de T9. Aneurisma calcificado esplénico.

Impresión diagnóstica:
Focos de condensación - atelectasia y opacidad en vidrio esmerilado en lóbulo inferior derecho, que pueden traducir focos de contusión pulmonar. Cardiomegalia. Dilatación aneurismática de la aorta ascendente. Ateromatosis aortocoronaria y de vasos supraaórticos. Múltiples fracturas de los arcos costales derechos según lo descrito, destacando las fracturas en dos y tres partes de T8 a T10, con cabalgamiento de T8 yT9. Fracturas de los cuerpos vertebrales de T6, T9 y T11, de aspecto compresivo.